TC de tórax

Hallazgos:
Árbol tráqueo-bronquial principal permeable. Grandes vasos mediastínicos de trayecto normal. La arteria pulmonar principal mide 33 mm. Se observan numerosos nódulos pulmonares bilaterales compatibles con metástasis. Se mide 3 de ellos de mayor tamaño ubicados en: Segmento apical del LSD; dos nódulos de 12 y 10 mm. Segmento apicoposterior del LSI: 12 mm. Condensación basal derecha del lóbulo medio y lóbulo inferior con broncograma aéreo y perdida de volumen pulmonar asociado a leve derrame pleural ipsilateral. No se observa linfonodos mediastínicos aumentados de tamaño. Corazón de tamaño normal. Derrame pericárdico leve. Se observa filtro en vena cava inferior.

Impresión diagnóstica:
Múltiples lesiones nodulares bilaterales compatible con metástasis de primario conocido. Condensación basal derecho con atelectasia parcial del LID y lóbulo medio. Leve derrame pleural derecho. Aumento de calibre de la arteria pulmonar. Leve derrame pericárdico.